TOMOGRAFÍA COMPUTADA DE TÓRAX

DESCRIPCIÓN DE HALLAZGOS:
Abundantes placas ateromatosas calcificadas en las paredes aórticas. Importante elongación de la aorta descendente, de trayecto tortuoso y con importante acodadura en su tercio distal. La raíz aórtica mide 2.5 cm a nivel del anillo, 3,9 cm en la porción sinusal y 3 cm en la unión sinotubular (sin cambios significativos con respecto a examen previo). El diámetro máximo a nivel de la porción ascendente es de 3.6 cm (sin variación con respecto a examen previo). La aorta descendente proximal presenta un a zona de dilatación cilíndrica que alcanza un diámetro de aproximadamente 3.6 cm (sin variación con respecto a examen previo). Discreta dilatación fusiforme en la aorta descendente distal, alcanzando un diámetro de 3.6 cm. (en control previo media 3,3 cm). Placas ateromatosas calcificadas en los vasos supraaórticos, sin estenosis significativa de ellas. El árbol traqueo bronquial principal se observa permeable. No observo linfonodos mediastínicos aumentados de tamaño. Cámaras cardiacas de tamaño dentro de rangos normales. Calcificaciones en arterias coronarias. No observo derrame pleural. No observo derrame pericárdico. Algunas imágenes lineales de aspecto residual en lóbulo inferior izquierdo y lóbulo medio. Pequeño nódulo de 3 mm en el segmento anterior del lobulo superior derecho. Imágenes centrolobulillares en el segmento lateral del lobulo medio que

IMPRESIÓN:
IR: Control de aneurisma aortico, con discreto aumento (3 mm) de la dilatacion de aorta descendente distal.